Informe de TC de tórax
Hallazgos: Vía aérea principal permeable. Pulmones adecuadamente insuflados, sin imágenes de condensación. Cambios de aspecto cicatricial en ambos lóbulos superiores y en el segmento apical del lóbulo inferior izquierdo con la presencia de nódulos sólidos, parcialmente calcificados y engrosamiento pleural focal con atelectasias subsegmentarias de predominio a izquierda, probablemente reflejando secuelas de infección granulomatosa. Pequeños focos de vidrio esmerilado en los segmentos medial del lóbulo medio y en los segmentos basal medial y anteromedial de los lóbulos inferiores derecho e izquierdo respectivamente, probablemente de naturaleza inflamatoria - Infecciosa. Trazas de enfisema centroacinar en el lóbulo medio y en los segmentos anteromedial del lóbulo inferior izquierdo y en el segmento apicoposterior de lóbulo superior del mismo lado. No se observa derrame pleural. Corazón de tamaño normal. Pericardio sin alteraciones Grandes vasos mediastínicos de trayecto normal. Leve dilatación del tronco de la arteria pulmonar, mide hasta 32 mm. No se observan linfonodos mediastínicos aumentados de tamaño. Espondilosis dorsal.
Impresión diagnóstica: Examen sin evidencia de diseminación en el tórax. Cambios cicatriciales en ambos lóbulos superiores. Nódulos pulmonares calcificados bilaterales, de aspecto secuelar. Enfisema leve. Leve dilatación del tronco de la arteria pulmonar, sugerente de hipertensión pulmonar. Tenues opacidades de predominio en lóbulo inferior derecho, posiblemente naturaleza inflamatoria - Infecciosa.